Tomografía computada de tórax

Hallazgos:
Árbol tráqueo bronquial principal permeable. No se observa focos de condensación ni nódulos mayores de 6 mm. Enfisema paraseptal y centrolobulillar de predominio póstero-superior, sin cambios. Tenues densidades centrolobulillares distribuidas de predominio en los lóbulos superiores. Áreas de retículo intralobulillar asociado a bronquiolectasias por tracción aisladas, de predominio en lóbulos inferiores y pericisurales sin cambios significativos. Corazón de tamaño normal. Calcificaciones de los velos de la válvula aórtica. Superficies pleurales y pericardio sin alteraciones. Grandes vasos mediastínicos de calibre y trayectos habituales. Placas de ateroma parcialmente calcificadas aórticas. No se identifica linfonodos mayores de 10 mm. Esqueleto torácico sin lesiones infiltrativas. Pequeño nódulo hipervascular esplénico de 6 mm, posiblemente hemangioma.

Impresión:
Enfisema pulmonar asociado a escasos elementos de fibrosis y bronquiolitis respiratoria, en relación con hábito tabáquico, sin cambios. Ateromatosis aórtica.